Tomografía computada de tórax
Hallazgos: Tráquea y bronquios principales permeables y de calibre normal. En ambos pulmones se observan extensas áreas de condensación de distribución periférica y peribroncovascular, que predominan en las regiones inferiores de ambos pulmones, las cuales se asocian a algunos nódulos no mayores de 6 mm. No se observa derrame pleural. Ateromatosis aórtica. Corazón de tamaño normal. Linfonodos mediastínicos aumentados de tamaño de hasta 11 mm de diámetro. Las alteraciones visualizadas en el parénquima pulmonar son compatibles con una neumonía organizada.